TC DE TÓRAX
HALLAZGOS: Árbol traqueo-bronquial principal permeable. Bronquiolectasias aisladas subpleurales en el segmento anterior de lóbulo superior izquierdo (imagen 77). Nódulo de 4 mm en el segmento apical del lóbulo superior derecho (imagen 47). No se observa imágenes de condensación. Superficies pleurales y pericardio sin alteraciones. Corazón de tamaño normal. Grandes vasos mediastínicos de trayecto y calibre normales. No se observan linfonodos mediastínicos aumentados de tamaño. Fracturas costales consolidadaas con adecuado alineamiento de sus partes en el arco anterior de la 10° y 11° costillas derechas y en el arco anterior de la 4°, 5°, 6° y 7° costillas izquierdas.
IMPRESIÓN DIAGNÓSTICA: Fracturas costales bilaterales de aspecto antiguo.